Tomografía computada de tórax
Hallazgos: Vía aérea central permeable, con algunos fenómenos de impactación mucosa en la vía aérea distal. No se observa focos de condensación ni nódulos mayores de 4 mm. No se observa derrame pleural. Grandes vasos mediastínicos de calibre conservado, con placas de ateroma mixtas aórticas, especialmente en aorta descendente. Corazón de tamaño normal. Calcificaciones en arterias coronarias. Linfonodos mediastínicos de tamaño normal.
Impresión: Examen sin evidencias de diseminación macroscópica intratorácica. Ateromatosis cálcica aórtica y de arterias coronarias.